TOMOGRAFÍA COMPUTADA DE TÓRAX

HALLAZGOS:
Vía aérea principal permeable, escasas secreciones en el origen del bronquio fuente derecho. Focos de vidrio esmerilado parcheados bilaterales peribroncovasculares y periféricos, algunos en halo reverso, que comprometen todos los lóbulos pulmonares, mayores a derecha. No se observa focos de condensación. Tampoco derrame pleural. Grandes vasos mediastínicos de calibre normal. Corazón de tamaño normal, no se observa derrame pericárdico. Sin lesiones óseas de carácter agresivo. Linfonodo paratraqueal superior derecho de 12 mm. Disminución difusa de la densidad hepática, compatible con esteatosis.

IMPRESIÓN:
Hallazgos pulmonares altamente sugerentes de neumonía por Covid 19. Adenopatía paratraqueal derecha.